Descripción de hallazgos: Bronquios permeables, de calibre conservado. Banda atelectásicas basales izquierda. Leve a moderado derrame pleural izquierdo, con engrosamiento pleural, sin evidentes engrosamientos nodulares. Condensación en el lóbulo inferior izquierdo asociado al derrame. No se observan nódulos pulmonares. Cuerpo extraño metálico (perdigón) en la periferia de la base pulmonar derecha. Grandes vasos de calibre y trayecto normal. Calcificaciones parietales aórticas y en arterias coronarias. Clips quirúrgico de revascularización miocárdica. Corazón aumentado de tamaño. Pericardio sin alteraciones. Linfonodos mediastínicos normales. Suturas metálicas esternales. Cuerpo extraño metálico en el músculo dorsal ancho derecho.
Impresión: Leve a moderado derrame pleural izquierdo. Condensación atelectásica en el lóbulo inferior izquierdo, asociado al derrame. Cardiomegalia. Arteriosclerosis aórtica y de arterias coronarias.